Hallazgos: Examen con adecuada opacificación del tronco de la arteria pulmonar y sus ramas, sin identificarse defectos de llene compatibles con trombos. Grandes vasos mediastínicos permeables, de calibre normal. El tronco de la arteria pulmonar mide 20 mm. Ateromatosis aórtica. Corazón de tamaño normal, con relación VD/VI menor a 1. Ateromatosis coronaria. No se observa derrame pleural ni pericárdico. No se observan linfonodos mayores de 10 mm. Vía aérea principal permeable. Leve enfisema paraseptal y centroacinar. Focos de vidrio esmerilado periféricos bilaterales, algunos de morfología redondeada, que comprometen todos los lóbulos pulmonares, de distribución predominantemente periférica y con discreto mayor compromiso de las regiones basales, asociado a engrosamiento septal bilateral. No se identifican lesiones óseas de aspecto agresivo.
Impresión: Examen sin evidencia de tromboembolismo pulmonar. Neumonía multifocal, con patrón altamente sugerente de COVID-19. Leve enfisema pulmonar. Ateromatosis aortocoronaria.